Informe de TC de tórax

Descripción de hallazgos:
Aorta torácica de calibre y trayecto conservado. Secuelas de canulación en la aorta ascendente distal. No se identifican pseudoaneurismas. No evidencia de hematoma murales ni flap de disección. Las medidas de la aorta son las siguientes: Segmento Medida (mm) Anillo valvular aórtico 22 Porción sinusal 26x27x22 Unión sino-tubular 23 Aorta ascendente proximal 25 x 26 Aorta ascendente distal 24 Arco aórtico transverso 20 Aorta descendente proximal 19 Aorta descendente supradiafragmática 18 Tronco de la arteria pulmonar de 32 mm de diámetro. No se identifican defectos tromboembólico, sin en arterias centrales. Cambios postquirúrgicos de reemplazo valvular mitral, con válvula mecánica y cierre orejuela izquierda. Leve dilatación auricular izquierda, sin cambios. Pericardio levemente engrosado postquirúrgico, sin evidencias de hemos pericardio. Adecuada representación de arterias coronarias. Electrodos epicardíacos. Troncos vasculares supraaórticos permeables. Origen común desde el tronco braquiocefálico de la AC común izquierda. Linfonodos mediastínicos múltiples. Líquido mediastínico postquirúrgicos. No se identifican hematomas en mediastino. Catéter venoso yugular derecho con extremo distal en vena cava superior. Leve cantidad de neumomediastino. Neumotórax bilateral en contexto post quirúrgico, leve a derecha y mínima a izquierda. Tráquea y bronquios de calibre normal, permeables. Múltiples secreciones traqueobronquiales. Leve engrosamiento difuso de las paredes bronquiales. Engrosamiento del intersticio periférico y peribroncovascular, de aspecto congestivo. Atelectasia del segmento basal de ambos lóbulos inferiores, mayor a derecha. Leve derrame pleural bilateral. Esqueleto torácico sin lesiones destructivas. Suturas esternales sin alteraciones. Pequeño hematoma de pared preesternal de 16 mm. De edema muscular del tejido celular subcutáneo adyacente al plano quirúrgico. Discreta cantidad de enfisema a la pared asociada a línea

Impresión:
Cambios postquirúrgicos de recambio valvular mitral y cierre de orejuela izquierda. Leve cantidad de líquido mediastínico asociado a leve neumomediastino y leve neumotórax bilateral en contexto postquirúrgico recientes. Bandas atelectásica en ambos lóbulos inferiores, mayor a derecha. Secreciones traqueobronquiales. Leve derrame pleural bilateral. Signos de congestión pulmonar. Dilatación de la arteria pulmonar.